Informe de TC de tórax

Descripción de hallazgos:
Árbol traqueobronquial principal permeable. No se observan focos de condensación. Persisten sin variaciones los nódulos paracisural derecho (imagen 218), los nódulos en vidrio esmerilado del segmento apico-posterior del LSI (imagen 107) y del segmento basal lateral del LII (imagen 202) y el nódulo sólido del segmento basal anteromedial del LII (imagen 263). Los nódulos de mayor tamaño miden hasta 6 mm (218 y 263) No se han agregado nuevos nódulos. Superficies pleurales y pericárdicas sin alteraciones. Corazón de tamaño normal. Grandes vasos mediastínicos de calibre y trayecto normales. No se observan linfonodos mediastínicos aumentados de tamaño. Timo en mediastino anterior de aspecto normal. Esqueleto torácico sin lesiones.

Impresión diagnóstica:
Control de nódulos pulmonares, estables.